TC de tórax

Hallazgos:
Árbol tráqueo-bronquial principal permeable. Grandes vasos mediastínicos de trayecto y calibre normal. Pulmones bien insuflados, sin evidencias de condensación. Pequeños nódulos calcificados en segmento apical del lóbulo superior derecho de 2,5 mm y en el segmento superior del lóbulo inferior derecho de 2,1 mm. Fina banda atelectásica basal izquierda. No se observa derrame pleural. No se observa linfonodos mediastínicos aumentados de tamaño. Corazón de tamaño normal. Derrame pericardico leve a moderado.

Impresión diagnóstica:
Derrame pericardico. Nódulos pulmonares derechos calcificados.